Tomografía computada de tórax
Hallazgos: Examen técnicamente adecuado, con buena opacificación de la arteria pulmonar y sus ramas. No se observan defectos de llene en el árbol arterial pulmonar compatibles con trombos. Tronco de la arteria pulmonar de 20 mm de diámetro. Cámaras cardiacas de tamaño conservado, con relación VD/VI < 1. Calcificaciones en vasos coronarios. Grandes vasos mediastínicos de calibre y trayecto normales. Placas hipodensas en arco de la aorta, y en porción ascendente y descendente, algunas parcialmente calcificadas. También se observan placas hipodensas en vasos supraaórticos. No se observan linfonodos mediastínicos aumentados de tamaño. Pericardio sin alteraciones. No se observa derrame pleural. Árbol traqueo-bronquial principal permeable. Pulmones adecuadamente insuflados, sin imágenes de condensación ni nódulos mayores de 5 mm. Pequeño nódulo pulmonar de 3 mm en segmento anterior del lóbulo superior derecho (imagen 109), inespecífico. Pequeños opacidades micronodulares periféricas, posiblemente en contexto de una bronquiolitis respiratoria. Esqueleto torácico sin lesiones destructivas ni infiltrativas. Disminución de altura de algunos cuerpos vertebrales dorsales medios. Pequeña hernia hiatal por deslizamiento
Impresión: Examen actual sin evidencias de tromboembolismo pulmonar. Ateromatosis aortocoronaria y de vasos supraaórticos. Pequeña hernia hiatal